HALLAZGOS: Vía aérea principal permeable. Lóbulo medio disminuido de volumen con una bronquiectasia cilíndrica aislada en el segmento medial del lóbulo medio. Parénquima pulmonar sin imágenes de condensación ni nódulos pulmonares, con algunas áreas atenuación en mosaico. Superficies pleurales y pericardio sin alteraciones. Corazón de tamaño normal. Grandes vasos mediastínicos de calibre y trayecto normal. La aorta ascendente levemente dilatada, mide 43 mm y la descendente mide 28 mm. El tronco de la arteria pulmonar mide 30 mm. No se observa linfonodos mediastínicos aumentados de tamaño. Defecto diafragmático anterior de 4.5 x 2.3 cm a través del cual se observa salida de contenido adiposo abdominal. Pequeño nódulo tiroideo izquierdo de 5 mm. Hernia hiatal. Esqueleto torácico sin alteraciones. Nódulo suprarrenal derecho homogéneo de 2 cm.
IMPRESIÓN: Hernia de Morgagni sin signos de complicación. Hernia hiatal. Atelectasia parcial del lóbulo medio y bronquiectasia aislada en este lóbulo. Aumento del calibre del tronco de la arteria pulmonar sugerente de hipertensión pulmonar. Leve dilatación de aorta ascendente. Pequeño nódulo tiroideo.